TOMOGRAFÍA COMPUTADA DE TÓRAX

DESCRIPCIÓN DE HALLAZGOS:
Árbol traqueo-bronquial principal permeable. Bronquiectasias por tracción, asociado a panal subpleural bilateral Áreas de vidrio esmerilado de predominio lóbulo superior derecho, más confluentes y conformando imágenes de condensación en el segmento apical. No se reconocen nódulos pulmonares sospechosos. No se identifica derrame pleural ni pericárdico. Corazón aumento de tamaño. Tronco de la arteria pulmonar mide 32 mm. Resto de los grandes vasos mediastínicos de trayecto calibre conservado. No se observan linfonodos mediastínicos mayores de 10 mm. Cambios degenerativos de la columna dorsal. No se identifican lesiones traumáticas ni infiltrativas evidentes.

IMPRESIÓN DIAGNÓSTICA:
Enfermedad pulmonar difusa, con elementos de fibrosis, con patrón tipo UIP. Imágenes en vidrio esmerilado parcialmente condensantes, pueden tener origen inflamatorio - infeccioso o bien, ser una exacerbación de la enfermedad de base. Cardiomegalia. Signos de hipertensión pulmonar.